TC DE TÓRAX

DESCRIPCIÓN DE HALLAZGOS:
Árbol traqueo- bronquial principal permeable. Alteración pulmonar difusa caracterizada por opacidades reticulares de distribución periférica asociado a bronquiolectasias por tracción de predominio en segmentos basales derechos y en el lóbulo medio. No se observa panal. En el lóbulo inferior derecho se observa pequeños focos periféricos de consolidación. No se observa derrame pleural. Leve derrame pericárdico. Corazón de tamaño normal. Dilatación de la arteria pulmonar, mide 32 mm. Resto de grandes vasos mediastínicos de trayecto y calibre normales. Ateromatosis cálcica de arterias coronarias, con raíz aórtica, arco aórtico y descendente. Placas cálcicas en troncos supraaórticos. Adenopatías cervicales inferiores bilaterales de hasta 17 mm. Adenopatías mediastínicas prevasculares, paraaórticas, paratraqueales bilaterales superiores e inferiores y subcarinales de hasta 19 mm. Adenopatías hiliares derechas de hasta 23 mm. Linfonodos hiliares derechos calcificados. Adenopatías retrocrurales derecha de hasta 11 mm. Esqueleto torácico sin lesiones traumáticas ni destructivas.

IMPRESIÓN:
Adenopatías cervicales inferiores bilaterales, mediastínicas e hiliares derechas y retrocrurales, compatible con síndrome linfoproliferativo. Enfermedad pulmonar difusa, con elementos de fibrosis. Pequeños focos neumónicos del lóbulo inferior derecho. Leve derrame pericárdico. Dilatación del tronco de la arteria pulmonar. Ateromatosis aortocoronaria y de troncos supraaórticos.